Tomografía computada de tórax

Descripción de hallazgos:
Árbol traqueo-bronquial principal permeable. Pulmones adecuadamente insuflados, no se observa imágenes de condensación. No se observa nódulos mayores de 5 mm. Superficies pleurales y pericardio sin alteraciones. Corazón de tamaño normal. Grandes vasos mediastínicos de trayecto y calibre normales. Aorta elongada y tortuosa, la porción ascendente mide 43 mm de diâmetro. Placas ateromatosas aórticas y coronarias. Linfonodo retrotraqueal de 7 mm, sin cambios. Esqueleto torácico sin lesiones traumáticas ni infiltrativas evidentes. Espondilosis dorsal. Reservorio en pared torácica derecha con catéter con extremo distal en aurícula derecha.

Impresión:
Examen sin hallazgos de diseminación torácica. Dilatación de aorta ascendente. Ateromatosis aortocoronaria.